Tomografía computada de tórax
Hallazgos: Adecuado nivel de contraste en arteria pulmonar. No se observan defectos de llene en arteria pulmonar ni ramas principales. Relación VD/VI < 1 Árbol tráqueo-bronquial principal permeable. Grandes vasos mediastínicos de trayecto y calibre normal. Pulmones bien insuflados, sin sombras de condensación ni nódulos. No se observa derrame pleural. No se observa linfonodos mediastínicos aumentados de tamaño. Corazón de tamaño normal.
Impresión diagnóstica: Examen negativo para trombo embolismo pulmonar. Resto del examen sin hallazgos de significado patológico.